TC de tórax

Hallazgos:
Tráquea y bronquios fuente permeables. Engrosamiento de las paredes bronquiales de los lóbulos inferiores, los que presentan tapones mucosos, especialmente a derecha. Esto se acompaña de tenues opacidades en vidrio esmerilado y micronodulares centrolobulillares. En el segmento basal lateral del LID se observa una opacidad nodular focal parcialmente definida de 15 mm, que no se visualizaba en estudio previo. Superficies pleurales y pericárdicas sin alteraciones. Corazón de tamaño normal. Grandes vasos mediastínicos de calibre y trayecto conservado. Ateromatosis aortocoronaria y de vasos supraaórticos. Reservorio de quimioterapia en la pared torácica anterior derecha, con su catéter intravascular, con su extremo distal en vena cava superior. No se observan linfonodos mediastínicos mayores de 10 mm de diámetro menor. Imágenes nodulares calcificadas en el lóbulo tiroideo derecho, sin cambios. Esqueleto torácico sin lesiones traumáticas ni destructivas evidentes.

Impresión diagnóstica:
Compromiso de aspecto inflamatorio del lóbulo inferior derecho. La opacidad pulmonar focal basal lateral derecha puede ser de origen inflamatorio. Se sugiere controlar en 6 - 8 semanas. Ateromatosis aorto coronaria y de vasos supraaórticos. Nódulos tiroideos.